Descripción de hallazgos:
Tráquea y bronquios permeables y de calibre normal. Enfisema centro lobulillar mayor en la mitad superior de ambos pulmones. Aumento de densidad en vidrio esmerilado en ambos pulmones, de predominio periférico asociado a opacidades lineales reticulares. Bronquioloectasias por tracción en el LID. Leve condensación subpleural posterior bilateral. Grandes vasos de configuración normal. La aorta ascendente mide 34 mm y la aorta descendente 26 mm. La arteria pulmonar principal mide 27 mm. Placas calcificadas en la pared aórtica y las arterias coronarias. Corazón de tamaño normal. No se observa linfonodos mediastínicos aumentados de tamaño.

Impresión:
Enfisema pulmonar. Signos de enfermedad intersticial asociada al tabaco. Leve condensación atelectásica subpleural basal posterior bilateral. Arteriosclerosis aórtica y de arterias coronarias.